INFORME DE TC DE TÓRAX
ANTECEDENTES CLÍNICOS: CA de próstata en tratamiento con quimioterapia. Se cuenta con tomografía de marzo del 2016.
HALLAZGOS: Tráquea y bronquios permeables. No se observan focos de condensación. Pequeño nódulo de 3 mm basal izquierdo, sin cambios. Tenue opacidades lineales y aumento atenuación en vidrio esmerilado subpleural en los lóbulos inferiores y regiones apicales. No se observa derrame pleural. Grandes vasos del mediastino y corazón sin cambios. No se observan adenopatías hiliares o mediastínicas. Persisten la lesiones óseas en columna y parrilla costal izquierda visualizadas previamente sin variaciones.
IMPRESIÓN: Pequeño nódulo pulmonar basal izquierdo sin variaciones. Lesiones óseas metastásicas sin variaciones. Patrón de enfermedad pulmonar intersticial inicial.